Antecedentes:
Cáncer de colon. Se compara con examen de abril de 2018.

Descripción de hallazgos:
Vía aérea principal permeable, con algunas secreciones en el bronquio fuente derecho. Discreta dilatación bronquial en los lóbulos inferiores. Algunos nódulos pulmonares bilaterales calcificados, benignos y otros pequeños nódulos no mayores de 2 mm, sin cambios. No han aparecido nódulos sospechosos, focos de condensación ni derrame pleural. Grandes vasos mediastínicos permeables, con placas de ateroma parcialmente calcificadas parietales aórticas. Reservorio de quimioterapia en región pectoral derecha, con extremo distal de catéter en vena cava superior. Corazón de tamaño normal. No se observa derrame pericárdico. No se observa adenopatías. Pequeño nódulo calcificado tiroideo derecho. No se observan lesiones óseas destructivas.

Impresión diagnóstica:
Examen sin cambios significativos.